TC de tórax
Descripción de hallazgos: Tráquea y vía aérea central permeables. Nódulo calcificado en lóbulo superior derecho de 4 mm, sin cambios (imagen 64). El nódulo alargado de 3 mm en lóbulo medio no ha variado (imagen 98). Un nódulo de 3 mm en nódulo superior derecho no ha variado en forma significativa (imagen 40). No se ha agregado nuevos nódulos pulmonares. Reservorio subcutáneo en pared torácica superior izquierda, con extremo distal de catéter en vena cava superior. No hay adenopatias o masas mediastínicas. Corazón y grandes vasos del mediastino de calibre y trayecto normal. No se demostró lesiones óseas.
Impresión diagnóstica: Sin evidencias de diseminación torácica. Nódulos pulmonares, estables.